Informe de TC de tórax

Descripción de hallazgos:
Vía aérea principal permeable. Tubo traqueal insinuado en bronquio fuente derecho. Derrame pleural derecho moderado y leve izquierdo. Atelectasia parcial de los lóbulos inferiores. Enfisema paraseptal y centrolobulillar pulmonar bilateral. No se identifica nódulos sospechosos. Aumento de calibre de la aorta ascendente hasta 41 mm. Grandes vasos mediastínicos permeables. Corazón de tamaño normal. No se observa derrame pericárdico. No se identifica adenopatías mediastínicas. Catéter yugular derecho con extremo distal en vena cava superior y catéter yugular izquierdo con extremo distal en vena cava superior. Esqueleto torácico sin lesiones destructivas.

Impresión diagnóstica:
Derrame pleural bilateral. Dilatación de aorta ascendente. Intubación monobronquial derecha. Enfisema pulmonar leve.